Descripción de hallazgos: Vía aérea principal permeable. No se observa imágenes de condensación. Dos nódulos pulmonares calcificados, benignos. No se observa derrame pleural. Grandes vasos mediastínicos de calibre y trayecto normales. Corazón de tamaño normal. Linfonodos mediastínicos de tamaño normal, algunos calcificados. Nódulo sólido mamario derecho de 9 mm, sin cambios.
Impresión diagnóstica: Pequeño nódulo mamario derecho sin cambios.